TC de tórax
Hallazgos: Tráquea y bronquios fuentes permeables. Condensación del segmento superior del lóbulo inferior izquierdo masiforme, con realce en la enteral administración de contraste, presenta áreas centrales hipodensas que determina amputación de las estructuras broncovasculares para dicho lóbulo y se extiende hacia el hilio, contacta la aorta descendente en aproximadamente un 25% de la circunferencia del vaso, con pérdida del plano de clivaje adiposo entre ambas estructuras. Múltiples nódulos sólidos en todos los segmentos pulmonares de distribución al azar y de distintos tamaños, algunos se encuentran cavitados. Superficies pleurales y pericardio sin alteraciones. Corazón de tamaño normal. Grandes vasos mediastínicos de trayecto y calibre normales. Origen común de la arteria carótida izquierda y del tronco braquiocefálico. Múltiples adenopatías cervicales bajas izquierdas, paratraqueales superiores derechas e inferiores bilaterales, paraaórtica y subaórticas. La mayor subaórtica, mide 14 mm. No se aprecia lesiones óseas traumáticas ni destructivas.
Impresión: Masa pulmonar del LII, de aspecto neoplásico, asociada a múltiples nódulos pulmonares y adenopatías mediastínicas y cervicales bajas, con aspecto de implantes secundarios.